Tomografía computada de tórax
Descripción de hallazgos: Examen técnicamente adecuado, con buena opacificación de la arteria pulmonar y sus ramas. No se observan defectos de llene en el árbol arterial pulmonar compatibles con trombos. Tronco de la arteria pulmonar de 29 mm de diámetro. Linfonodo paratraqueal inferior derecho y subaortico de hasta 11 mm. Superficies pleurales y pericardio sin alteraciones. Árbol traqueo-bronquial principal permeable. Imagen cistoidea de 13 mm en el segmento posterior del lóbulo superior derecho. Pulmones adecuadamente insuflados, sin imágenes de condensación ni nódulos. Atelectasias subsegmentarias bibasales.
Impresión: Examen sin evidencias de tromboembolismo pulmonar. Linfonodos mediastínicos aumentados de tamaño. Atelectasias subsegmentarias bibasales.